Descripción de hallazgos:
Árbol tráqueo-bronquial principal permeable. Arteria pulmonar aumentada de calibre a 3,2 cm. Pulmones bien insuflados, sin sombras de condensación ni nódulos. No se observa derrame pleural ni neumotorax. No se observa linfonodos mediastínicos aumentados de tamaño. Corazón de tamaño normal. Pericardio sin alteraciones. Múltiples lesiones blásticas oseas que comprometen cuerpos vertebrales, costillas, esternón, clavículas y humeros proximales.

Impresión:
Múltiples lesiones óseas blásticas de aspecto secundario.